Descripción de hallazgos: Examen limitado por artefacto de movimiento e hipoinsuflación. Adecuado contraste de arteria pulmonar y ramas principales. No se observan defectos de llene sugerentes de trombos. Aumento de calibre del tronco de la arteria pulmonar, mide 34 mm. Corazón aumentado de tamaño, con crecimiento de ambos ventrículos y una relación VD/VI menor a uno. No se observa derrame pericárdico. Calcificaciones en arterias coronarias. Aorta torácica de calibre conservado, con placas de ateroma parietales parcialmente calcificadas y calcificaciones en el plano valvular. Linfonodos mediastínicos paratraqueales superiores e inferiores bilaterales, prevasculares, subcarinales e hiliares bilaterales aumentados de tamaño hasta 12 mm. Vía aérea principal permeable. Enfisema pulmonar bilateral. Opacidad aumentada en difusa del parenquima en vidrio esmerilado, numerosas bronquiectasas y bronquiolectasias por tracción pulmonar bilaterales de predominio periférico, asociadas a áreas de panalización bilaterales. No se observan imágenes de condensación. No se observa derrame pleural ni neumotórax.
Impresión: Examen sin evidencias de tromboembolismo pulmonar. Enfermedad pulmonar difusa fibrotica en patron consistente con UIP, asociada a extenso componente en vidrio esmerilado que puede representar exacerbacion aguda de cuadro de base o sobreinfeccion por germen oportunista, entre otras posibilidades. Enfisema pulmonar. Signos de hipertensión pulmonar. Cardiomegalia con crecimiento biventricular. Adenopatías mediastínicas. Ateromatosis cálcica aórtica y de arterias coronarias.